HALLAZGOS:
Leve disminución de espesor y extensión del hematoma esofágico conocido, actualmente su espesor máximo esde 17 mm versus 21 en examen previo, ya no se extiende a la curvatura menor gástrica. También se han resuelto casi completamente las burbujas de gas de la pared del esófago proximal. Hipercaptación de la pared esofágica. No se observa neumomediastino ni colecciones mediastínicas. Leve disminución del derrame pleural bilateral. Vía aérea principal permeable. No se observa focos de condensación. Atelectasia parcial de los lóbulos inferiores. El catéter central izquierdo yugular se ha reemplazado por un catéter doble lumen, con extremo distal en vena cava superior. Persiste sin cambios la imagen hiperdensa del lumen esofágico distal posterolateral izquierda, descrita previamente. Resto del estudio sin variaciones significativas.